TC de tórax

Descripción de hallazgos:
Tras la administración del medio de contraste yodado, se obtuvo adecuada opacificación del tronco y las ramas de la arteria pulmonar hasta el nivel subsegmentario. La arteria pulmonar mide hasta 2,0 cm a nivel del tronco. Se identifican defectos de llenado luminales derechos en la rama para el segmento posterior del lóbulo superior, el origen de las ramas del lóbulo medio y en los segmentos basales del lóbulo inferior sugerentes de trombo. Cámaras cardiacas de tamaño conservado, con relación ventrículo derecho/ventrículo izquierdo menor a 1. No se observa derrame pericárdico Aorta torácica y grandes vasos de calibre conservado, con algunas placas de ateroma calcificadas. Campos pulmonares hipoinsuflados. Múltiples pequeños nódulos pulmonares de localización aleatoria de hasta 4 mm. en todos los lóbulos, con predominio en la periferia de los segmentos medios. Denso nódulo calcificado de 9 mm en la periferia del segmento superior del lóbulo inferior izquierdo. Derrame pleural bilateral de leve cuantía, de predominio izquierdo. Cambios posquirúrgicos de la pared torácica anterior, con suturas metálicas indemnes y aumento de la atenuación del tejido adiposo mediastínico, sin colecciones.

Impresión:
Signos de TEP comprometiendo ramas segmentarias derechas según lo descrito, sin evidencias de sobrecarga ventricular derecha. Nódulo calcificado del LID probablemente benigno. Pequeños nódulos pulmonares difusamente distribuidos de aspecto naturaleza inespecífica. Derrame pleural bilateral leve. Enfermedad ateromatosa aórtica leve.